Descripción de hallazgos: Examen limitado por artefacto de movimiento respiratorio. Vía aérea principal permeable. Han aparecido focos con atelectasia casi completa de los lóbulos inferiores. Grandes vasos mediastínicos permeables y de calibre conservado. Calcificaciones parietales aórticas y de troncos supraaórticos. Corazón globalmente aumentado de tamaño. Mínima cantidad de líquido pericárdico. Calcificaciones en arterias coronarias. No se observa linfonodos mediastínicos mayores de 10 mm. Sonda enteral avanzada a estómago. Catéter yugular derecho con extremo distal en vena cava superior. Esqueleto torácico sin lesiones de tipo infiltrativo. Nódulo tiroideo derecho hipodenso de 10 mm.
Impresión diagnóstica: Focos de condensación en lóbulo superior derecho y língula. Derrame pleural bilateral moderado, mayor que en examen previo. Atelectasia de los lóbulos inferiores. Ateromatosis aortocoronaria. Cardiomegalia.